INFORME DE TC DE TÓRAX

HALLAZGOS:
Árbol traqueo-bronquial principal permeable, con algunos fenómenos de impactación mucosa periféricos. No se observa imágenes de condensación. Pequeños nódulos pulmonares sólidos subpleurales de 4 mm en los segmentos basales posteriores del LID y del LII (imágenes 226 y 193). Superficies pleurales y pericardio sin alteraciones. Corazón de tamaño normal. Grandes vasos mediastínicos de trayecto y calibre normales. Placas calcificadas en el arco aórtico. No se observa linfonodos mediastínicos aumentados de tamaño. Esqueleto torácico sin lesiones traumáticas ni infiltrativas evidentes. Nódulos tiroideos hipodensos de hasta 14 mm en ambos lóbulos.

IMPRESIÓN DIAGNÓSTICA:
Pequeños nódulos pulmonares inespecíficos. Ateromatosis aórtica. Nódulos tiroideos bilaterales.